HALLAZGOS:
Artefacto de movimiento. Vía aérea principal permeable. Engrosamiento bronquial y septal bilateral, algo mayor a derecha, asociado a tenues opacidades centro lobulillares en vidrio esmerilado. Pequeño foco de condensación atelectásico periférico del lóbulo inferior derecho y foco de condensación atelectásico que compromete gran parte del lóbulo inferior izquierdo. No se observa neumotórax. Derrame pleural moderado a izquierda y laminar a derecha. Aorta permeable y de calibre normal, con algunas placas de ateroma parcialmente calcificadas parietales. Tronco de la arteria pulmonar mide 32 mm. Corazón de tamaño normal. Leve derrame pericárdico. No se observa linfonodos mediastínicos mayores de 10 mm. Enfisema de las partes blandas de la pared toracoabdominal bilateral, algo mayor a izquierda. Leve neumomediastino anterior. Fracturas multisegmentarias de los arcos costales 2do al 7mo a izquierda, algunas de ellas conminutas y desplazadas. Fracturas de aspecto antiguo del 8vo y 9no arcos costales posteriores bilaterales. Pequeña hernia hiatal por deslizamiento.

IMPRESIÓN DIAGNÓSTICA:
Focos de condensación atelectásico en lóbulos inferiores. Moderado derrame pleural izquierdo y laminar derecho. Signos de edema intersticial pulmonar. Enfisema de partes blandas de la pared toracoabdominal y leve neumomediastino. No se demostró neumotórax. Aumento de calibre de la arteria pulmonar. Fracturas costales multisegmentarias izquierdas, con los caracteres de tórax volante. Fracturas de aspecto antiguo de arcos posteriores bilaterales.